TC DE TÓRAX
ANTECEDENTES CLINICOS: Cáncer gástrico operado hace un año. Control. No se cuenta con tomografías previas. HALLAGOS: Árbol tráqueo bronquial principal permeable. No se observa imágenes de condensación. Enfisema paraseptal en ambos ápices pulmonares de predomino a izquierda asociado a algunas bulas a este nivel. Pequeño nódulo de 2 mm en segmento superior del lóbulo inferior izquierdo (imagen 90), inespecífico. No se observa nódulos mayores de 4 mm. Escasas atelectasias subsegmentarias bibasales. Superficies pleurales y pericardio sin alteraciones. Corazón de tamaño normal. Tronco de la arteria pulmonar de calibre normal, mide 22 mm. Grandes vasos mediastínicos trayecto y calibre normal. No se observa linfonodos aumentados de tamaño. Esqueleto óseo torácico sin lesiones traumáticas ni infiltrativas.
IMPRESIÓN: Sin evidencias de diseminación torácica de su patología de base. Moderado enfisema pulmonar.